TC de tórax

Antecedentes clínicos:
Imagen nodular en prótesis valvular aórtica visualizada en ecocardiograma. Recambio valvular aórtico con válvula biológica perimount n23 reciente.

Hallazgos:
Se identifica un nódulo hipodenso no calcificado de 4 mm, móvil, dependiente de aspecto ventricular del velo no coronariano de la válvula protésica. Velos valvulares de grosor normal. No se observa colecciones periprotésicas. Moderada cantidad de líquido en el mediastino y pericárdico, con algunas burbujas de gas, sin delimitarse colecciones, en contexto postquirúrgico. Aorta torácica ascendente con cambios postquirúrgicos en el aspecto anterior distal secundario a canulación. Hipertrofia ventricular concéntrica izquierda con espesor septal de 12 mm. Aurícula izquierda de tamaño normal. Arterias coronarias de origen normal, permeables. Arco aórtico con pequeñas placa ateroma calcificadas en la pared. Adecuada emergencia de los troncos vasculares supraaórticos, los que se encuentran permeables. Placas de ateroma hipodensas en origen de arteria subclavia izquierda que determina estenosis menor del 50%. Arteria subclavia derecha de 6 x 7 mm y arteria subclavia izquierda de 5,5 x 6 mm. Aorta torácica descendente de calibre normal. No se identifican hematomas murales ni flap de disección. Arteria pulmonar y sus ramas principales permeables, sin trombos. Pequeño trombo no oclusivo adherido a pared anterior de vena yugular interna derecha. Restante territorio venoso permeables Alambres de esternotomía continuos, no desplazados. Mínimo neumotórax residual izquierdo. Leve enfisema pulmonar paraseptal y trazas de enfisema centroacinar. No se identifica áreas de condensación. Derrame pleural bilateral moderado, mayor a derecha, con densidad de agua y sin signos de loculación. No se identifica adenopatías. No se identifica lesiones óseas destructivas. Mínimo enfisema partes blandas preesternal y pectoral izquierdo.

Impresión diagnóstica:
Cambios postquirúrgicos recientes de recambio valvular aórtico. Nódulo hipodenso móvil en velo valvular aórtico no coronario. Mínimo neumotórax izquierdo residual. Moderado derrame pleural bilateral. Hipertrofia concéntrica ventricular izquierda. Pequeño trombo reciente yugular derecho. Leve ateromatosis aórtica.